Descripción de hallazgos: Árbol traqueo-bronquial principal permeable. No se visualizan imágenes de condensación ni nódulos. Atelectasia subsegmentarias bibasales Derramel pleural laminar bilateral. Pericardio sin alteraciones. Corazón de tamaño normal. Grandes vasos mediastínicos de trayecto y calibre normales. Linfonodos paratraqueales aumentados en número, ninguno mayor a 10 mm. Esqueleto torácico sin lesiones.
Impresión: Derrame pleural laminar bibasal.